Hallazgos:
Árbol tráqueo-bronquial principal permeable. Grandes vasos mediastínicos de trayecto y calibre normal. Fina placa calcificada en el arco aortico. Pulmones bien insuflados, sin sombras de condensación ni nódulos. No se observa derrame pleural. No se observa linfonodos mediastínicos mayores de 10 mm en el eje menor. Linfonodo hiliar izquierdo de 9 mm.. Corazón de tamaño normal.

Impresión diagnóstica:
Ateromatosis calcica aortica.